TC de tórax

Hallazgos:
Examen limitado por artefactos de movimiento. Circulación pulmonar evaluable hasta el nivel segmentario. En el territorio vascular pulmonar no se observan defectos de llene que sugieran tromboembolismo. El tronco de la arteria pulmonar es de calibre conservado. Corazón de tamaño normal. La relación VD -VI es menor de 1. Aorta torácica con cambios ateromatosos principalmente del cayado y aorta descendente. Calcificación en la válvula aórtica. No se observan linfonodos hiliares o mediastínicos aumentado de tamaño. Tráquea y bronquios permeables. Leve derrame pleural bilateral , sin engrosamientos pleurales. Atelectasia pasiva en los lóbulos inferiores. Acuñamiento del cuerpo vertebral de T4.

Impresión:
Examen sin hallazgos sugerentes tromboembolismo pulmonar. Leve derrame pleural bilateral y atelectasia pasiva en los lóbulos inferiores asociado al derrame. Valvulopatía aórtica. Aterosclerosis aórtica.